Tomografía computada de tórax
Hallazgos: Árbol traqueobronquial principal permeable. PequeñoS nódulos pulmonares bilaterales menores de 3 mm (imágenes 62 y 64), posiblemente fenómenos de impactación mucosa. No se observa imágenes de condensación. Atelectasias subsegmentarias en LM y língula. Superficies pleurales y pericardio sin alteraciones. Corazón de tamaño normal. Grandes vasos mediastínicos de calibre y trayecto normales. Linfonodos mediastínicos de tamaño normal. No se observan lesiones traumáticas ni destructivas en el esqueleto torácico. Pequeña hernia diafragmática posterior derecha con contenido adiposo.
Impresión diagnóstica: Sin hallazgos significativos.